Hallazgos:
Vía aérea central permeable. Pulmones de volumen y arquitectura normales, no se demostró consolidación, nódulos o masas. Superficies pleurales, pericardio sin alteraciones. El corazón y los vasos del mediastino son de calibre y trayecto normales, no se observan adenopatías mediastínicas. No hay lesiones óseas destructivas torácicas.

Impresión:
Sin evidencia de diseminación torácica.